Descripción de hallazgos: Árbol tráqueo bronquial principal permeable. Estabilidad del compromiso intersticial pulmonar, caracterizado por la presencia de retículo intralobulillar y engrosamiento septal liso de distribución subpleural, sin un categórico gradiente apico-basal, asociado a leve dilatación bronquial y escasas bronquiolectasias por tracción en ambos lóbulos inferiores. No se ha agregado panalización ni otras bronquiectasias significativas. No se observa focos de condensación ni nódulos pulmonares sospechosos. No se identifica derrame pleural. Leve engrosamiento de la cisura mayor derecha sin cambios significativos, aunque se han agregado pequeñas calcificaciones. Corazón de tamaño normal. Pericardio fino, sin derrame Grandes vasos mediastínicos de trayecto y calibre conservado. Placas ateromatosas calcificadas aórticas, en vasos supraaórticos y coronarios. Linfonodos mediastínicos menores de 10 mm. Esqueleto torácico sin lesiones agresivas. Pequeña hernia hiatal por deslizamiento.
Impresión: Enfermedad pulmonar difusa leve, con discretos elementos de fibrosis y estable respecto a estudio de 2016. Ateromatosis aórtica, de vasos supraaórticos y coronarios. Pequeña hernia hiatal por deslizamiento.